Informe de TC de tórax

Hallazgos:
Árbol traqueo-bronquial principal permeable. No se observa imágenes de condensación ni nódulos sospechosos. Derrame pleural bilateral leve, algo mayor a izquierda. Atelectasia subsegmentaria basal izquierda y bandas atelectásicas a derecha. Pericardio sin alteraciones. Corazón de tamaño normal. Grandes vasos mediastínicos de trayecto y calibre normales. Ateromatosis cálcica de arco aórtico y aorta descendentes y de vasos coronarios. Linfonodos paracardíacos derechos levemente aumentados de tamaño hasta 6 mm. No se observa otros linfonodos mediastínicos aumentados de tamaño. Esqueleto torácico sin lesiones traumáticas ni infiltrativas evidentes. Imágenes nodulares hipodensas en ambos lóbulos tiroideos.

Impresión:
Derrame pleural bilateral leve. Ateromatosis aortocoronaria.